Tomografía computada de tórax
Hallazgos: Tráquea y bronquios principales permeables. En el segmento anterior del lóbulo superior izquierdo, adosado a la pleura, hay dos lesiones adyacentes entre sí, que en su interior presenta áreas con densidad líquida y gas, las lesiones que se describen miden 4 cm, una adyacente a la pleura anterior, y 2,7 cm, una levemente más posterior, y su morfología es sugerente de abscesos pulmonares. Tenues focos de aumento de la densidad del parénquima peribronquiales irregulares en el lóbulo superior derecho y lóbulo inferior derecho. No observo derrame pleural ni derrame pericárdico. Corazón y vasos del mediastino de calibre y configuración normal, no se evidencia adenopatías mediastínicas. Vía venosa izquierda con extremo distal a nivel del tronco venoso. Arteria pulmonar aumentada de calibre hasta 32 mm.
Impresión: Dos lesiones adyacentes entre sí con aspecto de abscesos pulmonares en el lóbulo superior izquierdo. Múltiples opacidades peribronquiales, de predominio en el lóbulo inferior derecho y lóbulo medio, más probablemente correspondiente a focos bronconeumónicos. Signos de hipertensión pulmonar.